Tomografía computada de tórax
Hallazgos: Árbol tráqueo bronquial principal permeable. En parénquima pulmonar no se observa masas ni nódulos sospechosos. Opacidad en banda relativamente retráctil en el segmento posterior del lóbulo inferior derecho, que pudiera corresponder a una cicatriz. No observo signos de compromiso intersticial. No observo derrame pleural. No observo neumotórax. Arteria pulmonar mantiene calibre normal. Calcificaciones aórticas y coronarias. Pericardio fino sin derrame. Corazón de tamaño normal. Esófago torácico de grosor parietal conservado, hernia hiatal de pequeño tamaño. Importante incremento de la cifosis dorsal con deformidad asociada a la caja torácica. No se observa adenopatías mediastínicas.
Impresión: Sin evidencias de lesión neoplásica intra torácica.